TC DE TÓRAX

HALLAZGOS:
Aorta torácica de calibre y trayecto conservados en todos sus segmentos, con placas de ateromas vulnerables en el arco aórtico y aorta descendente, sin flap de disección ni dilataciones aneurismáticas. Tronco de la arteria pulmonar de 34 mm de diámetro. Grandes vasos mediastínicos de calibre y trayecto conservados, con placas de ateromas mixtas en sus orígenes. Calcificaciones en las arterias coronarias. Corazón de tamaño normal, con calcificaciones en el anillo valvular aórtico. Linfonodos mediastínicos aumentada de tamaño, de hasta 11 mm en el grupo paratraqueal derecho y aortopulmonar. Superficies pleurales y pericardio sin alteraciones. Árbol traqueo-bronquial principal permeable. No se observan imágenes de condensación ni nódulos pulmonares de carácter sospechoso. Atelectasias subsegmentarias en la base izquierda. Esqueleto torácico sin lesiones traumáticas ni infiltrativas evidentes.

IMPRESIÓN:
Ateromatosis aortocoronaria. Aumento de diámetro del tronco de la arteria pulmonar. Adenopatías mediastínicas, inespecíficas.